Antecedentes clínicos: Cáncer renal etapa IV en tratamiento, se compara con tomografía de julio de 2018.
Descripción de hallazgos: Vía aérea principal permeable. No se observa condensaciones. Secuelas pleuropulmonares izquierdas y en el lóbulo medio. Los nódulos pulmonares bilaterales que se controlan han aumentado de tamaño en su mayoría, p.ej., un nódulo sólido del segmento medial del lóbulo medio que mide 7 mm (156) medía 5 mm, otro nódulo bilobulado del segmento basal lateral del lóbulo inferior derecho de 13 mm (195) medía 10 mm y otro nódulo intravascular d el segmento anterior del lóbulo superior izquierdo mide 13 mm (113) y medía 9 mm. Nódulo vidrio esmerilado del segmento apical de lóbulo superior derecho, sin cambios, mide 7 mm. No se observa derrame pleural ni pericárdico. Grandes vasos mediastínicos permeables y de calibre conservado. Corazón de tamaño normal. Adenopatías mediastínicas e hiliares de mayor tamaño, p.ej. un linfonodo paratraqueal superior derecho que medía 14 mm ahora mide 18 mm en el eje menor, un nódulo subaórtico que mide 18 mm medía 11 mm y un linfonodo hiliar derecho de 17 mm medía 15 mm, varios presentan centro hipodenso. Secuelas de fracturas costales anteriores derechas. Tenues imágenes hipodensas irregulares en algunos arcos costales y cuerpos vertebrales, inespecíficas.
Impresión: Aumento de tamaño de nódulos pulmonares bilaterales y de las adenopatías mediastínicas e hiliares.